TC de tórax

Descripción de hallazgos:
Árbol traqueobronquial principal permeable. Persisten numerosos nódulos pulmonares bilaterales: Nódulo del segmento basal lateral derecho mide 28 mm vs 32 mm (imagen 78). Nódulo del segmento superior del lóbulo inferior izquierdo mide 19 mm vs 24 mm (imagen 72). Nódulo de segmento basal posterior del lóbulo inferior izquierdo mide 16 mm vs 26 mm. (imagen 113). El resto de nódulos visibles también ha disminuido de tamaño y no han aparecido nuevos nódulos. Superficies pleurales y pericardio sin alteraciones. Corazón de tamaño normal. Placas ateromatosas complejas aórticas. Aterosclerosis coronaria. La vena braquiocefálica izquierda se representa como trayecto filiforme sin flujo, compatible con trombosis antigua. No se observa linfonodos mediastínicos aumentados de tamaño. Nódulo tiroideo izquierdo de 10 mm. No se observa lesiones óseas infiltrativas evidentes. Catéter de reservorio en zona pectoral derecha, con su extremo en la vena cava superior.

Impresión:
Disminución de tamaño de nódulos pulmonares. Ateromatosis aorto-coronaria. Nódulo tiroideo izquierdo, sin cambios respecto a estudio previo. Secuelas de trombosis de vena braquiocefálica izquierda.